Hallazgos: Arbol tráqueo bronquial principal permeable. No se observan focos de condensación. Nódulo de 6 mm en segmento anterior del lóbulo superior y de 3 mm en segmento superior del lóbulo inferior a izquierda. Superficies pleurales y pericardio sin alteraciones. Grandes vasos mediastínicos de calibre y trayecto normal. Corazón de tamaño conservado. Linfonodos mediastínicos de tamaño conservado. Esqueleto torácico sin lesiones.
Impresión: Pequeños nódulos pulmonares izquierdos de naturaleza indeterminada.